INFORME DE TC DE TÓRAX

HALLAZGOS:
Artefacto de movimiento respiratorio, que degrada la calidad de imagen. Vía aérea principal permeable. No se observa focos de condensación. Fenómenos atelectásicos bibasales. Leve enfisema centrolobulillar bilateral. Nódulo pulmonar completamente calcificado de 12 mm en el segmento basal medial del lóbulo inferior derecho (imagen 141). Pequeño nódulo de 2 mm en el segmento posterior de lóbulo superior derecho (imagen 75). No se observa derrame pleural. Grandes vasos mediastínicos de calibre conservado, con calcificaciones aórticas y en troncos supraaórticos. Corazón de tamaño normal. Calcificaciones coronarias. Leve cantidad de líquido pericárdico. Linfonodos mediastínicos de tamaño normal. Tiroides discretamente heterogénea, con nódulos hipodensos a derecha. Imágenes hipodensas renales bilaterales de aspecto quístico, la mayor izquierda de 41 mm. Esqueleto torácico sin lesiones destructivas.

IMPRESIÓN:
Nódulo pulmonar basal derecho, benigno. Enfisema pulmonar. Ateromatosis aortocoronaria y de troncos supraaórticos. Leve derrame pericárdico.